Antecedentes clínicos de sarcoma de partes blandas en control. Se dispone tomografía computada previa del 17 de noviembre del 2017 para comparar. Hallazgos. Tráquea y bronquios de calibre normal, permeables. Persisten los numerosos nódulos pulmonares bilaterales con leve aumento de tamaño al comparar con estudio previo. P.ej. un nódulo central en el lóbulo inferior derecho que medía 11 mm, mide 13 mm de un nódulo central en el lóbulo inferior izquierdo que medía 10 mm, mide 11 mm. No han aparecido nuevos nódulos. No se ha agregado áreas de condensación. Derrame pleural del bíceps. Corazón de tamaño y configuración normales. Arteria pulmonar de calibre conservado. Aorta calibre y trayecto normales. Catéter de quimioterapia yugular izquierdo con extremo distal en aurícula derecha. No se observan linfonodos hiliares o mediastínicos mayores de 1000 mm. Linfonodos cervicales inferiores y axilares normales. Pared torácica sin lesiones. Persiste una lesión ósea en el extremo medial clavicular derecha, más evidentes y con adelgazamiento cortical no visible en estudio previo. Pequeña lesión insuflante en la novena costilla derechaque estaba presente previamente.
Impresión: Control sarcoma metastásico. Leve incremento de tamaño de múltiples nódulos pulmonares bilaterales respecto del control previo. Lesiones óseas derechas de aspecto secundario. La lesión clavicular derecha presenta mayor compromiso cortical.